Informe de TC de tórax

Hallazgos:
Tráquea y bronquios principales permeables. Nódulo subpleural de 6 mm en el segmento apical del lóbulo superior derecho. Finas opacidades lineales en la periferia de língula del lóbulo medio y lóbulo inferior izquierdo. No observo derrame pleural. No hay adenopatías mediastínicas. Corazón de tamaño normal.

Impresión diagnóstica:
Pequeño nódulo pulmonar del lóbulo superior derecho, de aspecto indeterminado.